TC de tórax

Hallazgos:
Árbol traqueo-bronquial principal permeable. Bronquiectasias aisladas en el segmento superior del lóbulo inferior derecho. Pulmones adecuadamente insuflados, sin imágenes de condensación ni nódulos. Mínimo enfisema, de predominio paraseptal. Engrosamiento focal de la pleura en lóbulo superior derecho, de aspecto cicatricial. No se observa derrame pleural. Corazón de tamaño normal. Pericardio sin alteraciones. Grandes vasos mediastínicos permeables y de calibre normal. Ateromatosis marginal de la aorta. Placas de calcio en el territorio coronario izquierdo. No se observan linfonodos mediastínicos aumentados de tamaño. Cambios degenerativos multisegmentarios de la columna dorsolumbar. Hemangioma de cuerpo vertebral inferior.

Impresión:
Sin evidencias de diseminación tumoral en el pulmón. Leve enfisema pulmonar. Bronquiectasias en el lóbulo inferior derecho.